Tomografía computada de tórax
Descripción de hallazgos: Árbol tráqueo-bronquial principal permeable. Pulmones sin imágenes de condensación ni nódulos mayores de 3 mm. Leve enfisema paraseptal y centrolobulillar, mayor en lóbulos superiores. No se observa derrame pleural ni neumotórax. No se observa linfonodos mediastínicos aumentados de tamaño. Grandes vasos mediastínicos de trayecto y calibre normales. Corazón de tamaño normal.
Impresión: Leve enfisema pulmonar.